TC de tórax

Hallazgos:
Árbol traqueo-bronquial principal permeable. Masa pulmonar central del lóbulo superior izquierdo, con epicentro en el segmento apicoposterior, de realce heterogéneo, mide aproximadamente 57 x 45 x 37 mm en sus diámetros mayores. La masa retrae la cisura mayor y la pleura parietal, hacia medial compromete el hilio izquierdo rodeando el origen de los bronquios segmentarios del LSD, disminuyendo su calibre y amputando algunas ramas subsegmentarias; además rodea la bifurcación de la arteria pulmonar izquierda, sin un claro plano de clivaje. No se observa extensión al mediastino. Adyacente a la masa pulmonar se observan algunos pequeños nódulos satélite y opacidades en vidrio esmerilado. Trazas de enfisema pulmonar centroacinar. No se identifica derrame pleural ni neumotórax. Corazón de tamaño normal, sin derrame pericárdico. Calcificaciones coronarias. Grandes vasos mediastínicos de trayecto y calibre normales. Escasas calcificaciones parietales aórticas. No se observan linfonodos mediastínicos ni axilares aumentados de tamaño. Esqueleto torácico sin lesiones infiltrativas ni traumáticas. Pequeña hernia hiatal por deslizamiento. Porciones visibles del abdomen sin alteraciones.

Impresión:
Masa pulmonar del lóbulo superior izquierdo de aspecto neoplásico, con extensión hiliar ipsilateral, según lo descrito. Ateromatosis aortocoronaria. Pequeña hernia hiatal.